Informe de TC de tórax

Descripción de hallazgos:
Árbol traqueo-bronquial principal permeable. Traqueobroncomegalia. Extenso enfisema centrolobulillar y paraseptal con bulas de predominio en lóbulos superiores. Derrame pleural bilateral, leve a derecha y moderado a izquierda asociado a bandas atelectásicas bilaterales y atelectasia casi completa del lóbulo inferior izquierdo. Drenaje multi propósito por vía intercostal con extremo en relación a derrame pleural derecho, y a izquierda a nivel del seno costofrénico anterior. Bandas atelectásicas bilaterales. Condensación atelectásica de segmentos basales del lóbulo inferior izquierdo, algunas calcificaciones adosadas a la pleura. No se observa nódulos pulmonares sospechosos. Pericardio sin alteraciones. Corazón de tamaño normal. Grandes vasos mediastínicos de trayecto y calibre normales. Aorta ascendente mide 42 mm. Ateromatosis calcificada aortica, de vasos supraaorticos y coronaria. La rama interlobar de la arteria pulmonar izquierda muestra un defecto periférico no oclusivos compatible con tromboembolismo, que se extiende a las ramas segmentarias posterior bilateral, la que se presenta disminuido de tamaño, lo que sugiere secuelas de tromboembolismo no reciente. No se observan linfonodos mediastínicos aumentados de tamaño. Esqueleto torácico sin lesiones traumáticas ni infiltrativas evidentes. Espondilosis dorsal.

Impresión:
Tromboembolismo pulmonar de aspecto no reciente a izquierda. Derrame pleural bilateral. Atelectasia - Condensación del lóbulo inferior izquierdo. Enfisema pulmonar severo. Traqueobroncomegalia. Leve dilatación de aorta ascendente. Ateromatosis calcificada aortica, supraaortica y coronaria.